Hallazgos: En el territorio vascular pulmonar todos los vasos explorados presentan calibre normal, sin defectos de llene que sugieran un tromboembolismo actual. El tronco de la arteria pulmonar mide 2.5 cm y las cavidades derechas presentan tamaño y morfología conservada. No se observa derrame pericárdico. En el parénquima pulmonar han disminuido en forma significativa los focos de condensación que se visualizaban en examen del 12 de marzo y la lesión necrótica cavitada del lóbulo inferior derecho actualmente mide 1.7 cm. En ambos pulmones se observan lesiones quísticas, algunas de ellas de pared gruesa, la mayor de las cuales se ubica en el lóbulo inferior izquierdo y mide 2 cm de diámetro. Algunos de ellos se encuentran intimamente relacionados con el árbol bronquial. También se visualizan escasos pequeños nódulos, no mayores de 5 mm. No se observa derrame pleural.
Impresión: No se observan signos de tromboembolismo pulmonar. Regresión importante de los focos de condensación visualizados en examen previo y disminución de tamaño de la lesión abscedada del lóbulo inferior. Las lesiones quísticas visualizadas son inespecíficas. Pudieran estar en el contexto del compromiso infeccioso, pero en el diagnóstico diferencial se sugiere considerar una Histiocitosis.